TOMOGRAFÍA COMPUTADA DE TÓRAX
DESCRIPCIÓN DE HALLAZGOS: Tráquea y bronquios principales permeables, de calibre normal. Numerosos focos de vidrio esmerilado en todos los lóbulos, de distribución periférica y de predominio en el lóbulo inferior derecho. Sin nódulos, derrame pleural ni neumotórax. No se observa linfonodos mediastínicos mayores de 10 mm. Corazón de tamaño normal. Sin derrame pericárdico. Calcificación en anillo de la válvula mitral y ateromatosis calcificada en vasos coronaries. Grandes vasos mediastínicos de trayecto y calibre normal. Algunas placas parietales calcificadas en aorta. Esqueleto torácico sin lesiones infiltrativas ni traumáticas evidentes. Cambios degenerativos en columna dorsolumbar. Quiste renal izquierdo. Moderada diltación del colédoco.
IMPRESIÓN: Hallazgos compatibles con neumonía multifocal, patrón típico COVID-19. Ateromatosis aortocoronaria.